Hallazgos: Vía aérea principal permeable. Atelectasia parcial basal derecha. Leve derrame pleural derecho. Pequeños nódulos pulmonares bilaterales, menores de 4 mm. No se observa neumotórax. Grandes vasos mediastínicos de calibre conservado, con algunas placas de ateroma parietales aórticas. Corazón de tamaño conservado. Linfonodos hiliares bilaterales y paratraqueal inferior derecho de hasta 10 mm. Signos de Esofagectomía y ascenso gástrico restroesternal con cambios post quirúrgicos en el mediastino superior. No se observan colecciones mediastínicas.
Impresión: Signos de Esofagectomía con ascenso gástrico al tórax. Leve derrame pleural derecho, asociado a atelectasia basal ipsilateral. Ateromatosis cálcica aórtica.